TC DE TÓRAX
HALLAZGOS: Esqueleto torácico sin lesiones traumáticas ni infiltrativas evidentes. Leve dismorfia en un pequeño segmento del aspecto superior del cuarto arco costal anterior derecho, sin carácter patológico, de aspecto constitucional. Árbol traqueo-bronquial principal permeable. Pulmones adecuadamente insuflados, sin imágenes de condensación ni nódulos. Superficies pleurales y pericardio sin alteraciones. Corazón de tamaño normal. Grandes vasos mediastínicos de trayecto y calibre normales. No se observan linfonodos mediastínicos aumentados de tamaño.
IMPRESIÓN: Examen sin hallazgos significativos.